TC de tórax

Antecedentes:
Colangiocarcinoma recidivado, control de progresión. No se cuenta con tomografías previas.

Hallazgos:
Vía aérea principal permeable. Secreciones en el lumen de la tráquea. Divertículo traqueal posterolateral derecho. No se observa focos de condensación. Nódulo sólido periférico en el segmento basal posterior del lóbulo inferior derecho de 11 mm (imagen 96, serie 5) No se observa derrame pleural. Hernia diafragmática posterior derecha con contenido adiposo y grasa de colon. Grandes vasos mediastínicos permeables y de calibre conservado. Placas de ateroma parcialmente calcificadas parietales aórticas, con una placa de superficie ulcerada en el arco. Corazón de tamaño normal. No se observa derrame pericárdico. Calcificaciones en arterias coronarias. Linfonodos paracardíacos derechos levemente aumentados de tamaño de 8 mm. No se observa lesiones óseas infiltrativas. Tornillo en cabeza humeral izquierda.

Impresión:
Nódulo pulmonar del lóbulo inferior derecho, de naturaleza indeterminada. Pequeñas adenopatías paracardíacas derechas. Ateromatosis aortocoronaria.